Tomografía computada de tórax
Hallazgos: Vía aérea principal permeable. Se mantiene de similares características el engrosamiento pleuroparenquimatoso ápico posterior izquierdo asociado a vidrio esmerilado, que retrae levemente la cisura y algunos bronquiolos. No han aparecido nuevos focos de condensación ni nódulos sospechosos. Pequeños nódulos pulmonares bilaterales y quistes aéreos izquierdos sin cambios. Superficies pleurales sin alteraciones. Corazón de tamaño normal. Pericardio fino. Grandes vasos mediastínicos de trayecto calibre conservado. No se observan linfonodos mediastínicos, hiliares ni axilares aumentado de tamaño. Nódulo ovalado supratiroideo paramediano izquierdo captante del contraste de 14 mm. Tiroides prominente con pequeño nódulo tiroideo hipodenso izquierdo de 5 mm. No se observa lesiones óseas de aspecto agresivo.
Impresión: Engrosamiento pleuroparenquimatoso asociado a vidrio esmerilado apicoposterior izquierdo, sin cambios respecto a estudio previo. Nódulo supratiroideo izquierdo y pequeño nódulo tiroideo izquierdo. Resto sin cambios significativos que consignar.